Descripción de hallazgos: Tráquea y bronquios principales permeables. Pulmones adecuadamente insuflados, mínimo enfisema en lóbulos superiores, tenues opacidades centrolobulillares. No observo masas o nódulos pulmonares sospechosos. Las superficies pleurales, y en el pericardio no muestran alteraciones. Bocio difuso, heterogéneo y nodular. Aorta torácica moderadamente calcificada. Corazón de tamaño normal, hipertrofia septal en forma de "espolón". No observo derrame pleural ni pericárdico. No hay adenopatías mediastínicas.
Impresión diagnóstica: Signos de bronquiolitis respiratoria asociada a mínimo enfisema. Ateromatosis de aorta torácica. Hipertrofia septal del VI.